Informe de TC de tórax
Descripción de hallazgos: Vía aérea principal permeable, con algunas secreciones en el lumen de la tráquea. Leve a moderado derrame pleural derecho, con densidad de agua y sin signos de organización. Leve engrosamiento septal liso pulmonar bilateral. No se observa focos de condensación ni nódulos pulmonares de carácter sospechoso. Grandes vasos mediastínicos permeables y de calibre normal. Leve dilatación de arteria bronquial derecha proximal hasta 3,3 mm. Corazón de tamaño normal, leve derrame pericárdico. Calcificaciones en arterias coronarias. Aumento de grosor de las paredes del VI. Linfonodos mediastínicos normales. Catéter epicutáneo derecho con extremo distal en aurícula derecha. Atrofia de la glándula tiroides. Esclerosis de la plataforma superior de cuerpos vertebrales T9 y T11, los que se encuentran disminuidos de altura. Irregularidad y esclerosis del tercio proximal del cuerpo del esternón, con leve reacción perióstica de aspecto no agresivo. También hay irregularidad de la unión costocondral octava y novena derechas, pudiera ser secuelar traumático; todos estos hallazgos están en tomografía de diciembre de 2018.
Impresión: Leve a moderado derrame pleural derecho. Algunos signos de edema pulmonar. Leve derrame pericárdico. Hipertrofia ventricular izquierda.